Tomografía computada de tórax

Hallazgos:
Leve artefacto por movimiento respiratorio. Leve elevación del hemidiafragma izquierdo, con atelectasias subsegmentarias basales. Vía aérea principal permeable. No se observa focos de condensación. No se observa nódulos pulmonares mayores de 5 mm. No se identifica derrame pleural. Grandes vasos mediastínicos permeables, de calibre conservado. Corazón de tamaño normal, con aumento de grosor de las paredes del VI. No se observa derrame pericárdico. Linfonodos mediastínicos de tamaño normal. No se observa adenopatías hiliares ni axilares. Pequeña hernia hiatal por deslizamiento. Muy pequeños nódulos hipodensos tiroideos bilaterales. Esqueleto torácico sin lesiones de tipo infiltrativo.

Impresión:
Sin evidencias de diseminación secundaria. Hipertrofia ventricular izquierda.